TC de tórax

Descripción de hallazgos:
Árbol traqueo-bronquial principal permeable. Engrosamiento difuso de las paredes bronquiales. Moderado enfisema pulmonar bilateral, de predominio centrolobulillar y más evidente en los lóbulos superiores. Tenue atenuación en vidrio esmerilado, de distribución parcheada y predominio periférico, también en los lóbulos superiores, que se asocia a leve engrosamiento septal liso. No se observa focos de condensación ni nódulos sospechosos. Atelectasias subsegmentarias bibasales, más evidentes en língula. Superficies pleurales lisas, sin evidencia de derrame pleural. Corazón de tamaño aumentado, por dilatación aneurismática de la región apical del VI, que presenta una imagen lineal hipodensa compatible reemplazo adiposo. No se observa derrame pericárdico. Grandes vasos mediastínicos de calibre normal. Ateromatosis aortocoronaria. No se observa linfonodos mediastínicos aumentados de tamaño. Esqueleto torácico sin lesiones destructivas. Secuelas de fracturas costales a izquierda. Foco de adelgazamiento del parénquima renal izquierdo en el tercio medio, de aspecto cicatricial.

Impresión:
Moderado enfisema pulmonar. Vidrio esmerilado y engrosamiento septal en los lóbulos superiores, inespecífico, pudiera ser de origen inflamatorio o congestivo. Se sugiere controlar. Ateromatosis aortocoronaria. Secuela de aspecto isquémico apical en el VI.